Tomografía computada de tórax

Hallazgos:
Se logra adecuado contraste a nivel de arteria pulmonar y ramas segmentarias. Se observan defectos de llene sugerentes de trombos en tronco de arteria pulmonar derecha, segmento proximal de rama del lóbulo superior derecho, en rama del segmento superior y basales del LID y basales del LII. Arteria pulmonar a nivel de la bifurcación de calibre normal. Mide 23 mm. Cámaras cardiacas de tamaño normal, sin desviación de septo y con relación VD/VI menor a 1. Grandes vasos mediastínicos de trayecto y calibre normal. Árbol tráqueo-bronquial principal permeable. Pulmones bien insuflados, con bandas atelectásiccas bibasales. Se observan 2 pequeños nódulos pulmonares menores de 3 mm en segmento superior del LSD, uno de 3,5 mm en língula y un nódulo subpleural de 4 mm en cisura mayor derecha. Se observa escaso derrame pleural izquierdo. No se observa linfonodos mediastínicos aumentados de tamaño.

Impresión:
Examen positivo para tromboembolismo pulmonar, central y periferico, sin signos de sobrecarga del VD. Pequeños nódulos pulmonares de naturaleza indeterminada. Leve derrame pleural izquierdo.